Informe de TC de tórax

Hallazgos:
Árbol traqueo-bronquial principal permeable. Pulmones adecuadamente insuflados, sin imágenes de condensación ni nódulos sospechosos. Superficies pleurales y pericardio sin alteraciones. Corazón de tamaño normal. Calcificaciones coronarias. Aorta con calcificaciones parietales en el cayado. Resto de vasos mediastínicos de trayecto y calibre normal. Múltiples adenopatías hiliares bilaterales de hasta 21 mm a izquierda, subcarinales de 27 mm, ligamento pulmonar izquierdo de 18 mm, subaórticos de 19 mm, paraaórticos de hasta 12 mm, además de prevasculares y conglomerados paratraqueales superiores e inferiores bilaterales. También se observa en las cadenas mamarias algunas adenopatías, cervicales inferiores izquierdas y paracardíaca derecha de hasta 5 mm, sin calcificaciones evidentes ni realce significativo con el medio de contraste. Mínimos cambios degenerativos en la columna dorsal. No se observa lesiones óseas destructivas. Nódulo tiroideo derecho de 13 mm. Quistes renales bilaterales, mayores a derecha.

Impresión diagnóstica:
Múltiples adenopatías medistínicas e hiliares bilaterales, que pueden estar en contexto de un síndrome linfoproliferativo. Ateromatosis aortica y coronaria. Nódulo tiroideo derecho.